TC de tórax

Hallazgos:
Árbol tráqueo-bronquial principal permeable. No se observa imágenes de condensación ni nódulos mayores de 2 mm. Moderado enfisema paraseptal y centrolobulillar. Pleura sin alteraciones. Corazón de tamaño normal. Pericardio sin alteraciones. Dilatación a la altura de la unión entre el cayado aórtico y aorta descendente proximal (huso aórtico) con un diámetro de hasta 40 mm a este nivel. La aorta ascendente mide 35 mm. Calcificaciones en aorta. No se observa linfonodos mediastínicos aumentados de tamaño. Pequeña hernia diafragmatica posterior izquierda con contenido adiposo. Esqueleto óseo sin lesiones. Múltiples lesiones hepáticas quísticas. Quiste renal izquierdo.

Impresión:
Enfisema pulmonar moderado. Dilatación de la región del huso aórtico. Quistes hepatícos y renal izquierdo. .